Informe de TC de tórax
Hallazgos: Arteria pulmonar adecuadamente contrastada, de calibre normal. No se observan defectos de llene sugerentes de tromboembolismo pulmonar. Aorta permeable, de calibre normal, con placas de ateroma calcificadas en su pared. Corazón de tamaño normal. Calcificaciones valvulares mitroaorticas y ateromatosis calcica coronaria. Relación VD - VI menor de 1. Leve neumomediastino, de aspecto residual postquirúrgico. No se observa adenopatías mediastínicas ni hiliares. Leve derrame pleural bilateral, algo mayor a izquierda, asociado a condensaciones atelectásicas bibasales. En la region mas basal del derrame pleural izquierdo se observa un area espontaneamente densa compatible con componente hemático. Tráquea y bronquios principales permeables. Via venosa yugular interna derecha con extremo en cava superior. Sonda enteral en esófago avanzada hacia abdomen. No se observa neumoperitoneo.
Impresión: Examen negativo para tromboembolismo pulmonar. Signos de leve hemotorax izquierdo. Leve derrame pleural y atelectasias bibasales. Ateromatosis cálcica aórtica y coronaria.